TOMOGRAFÍA COMPUTADA DE TÓRAX
DESCRIPCIÓN DE HALLAZGOS: Árbol tráqueo-bronquial principal permeable. Grandes vasos mediastínicos de trayecto y calibre normales. El tronco de la arteria pulmonar mide 22mm. Pulmones bien insuflados, sin imágenes de condensación. Pequeño nódulo sólido de base pleural, de 5 mm en segmento basal posterior derecho. Nódulo sólido de 7mm en segmento basal lateral izquierdo y nódulo de 3 mm adyacente. Nódulo de 3 mm en el segmento basal anteromedial izquierdo. No se observa derrame pleural. No se observa linfonodos mediastínicos aumentados de tamaño. Corazón de tamaño normal.
IMPRESIÓN: Nódulos pulmonares de naturaleza indeterminada.